TC de tórax
Hallazgos: Árbol traqueo-bronquial principal permeable. No se identifica imágenes de condensación ni nódulos sospechosos. Pequeño nódulo calcificado en segmento superior del lóbulo inferior derecho, benigno. No se observa signos de enfermedad pulmonar intersticial. Superficies pleurales y pericárdica sin alteraciones. Corazón de tamaño conservado. Calcificación en anillo mitral. Ateromatosis coronaria. Grandes vasos mediastínicos de calibre y trayecto conservados. Pequeñas placas de ateromatosis aórtica. No se identifica linfonodos mediastínicos mayores de 10 mm. Esqueleto torácico sin lesiones agresivas. Osteocondrosis y espondilosis dorsal. Pequeña calcificación en el seno renal izquierdo de 3 mm.
Impresión diagnóstica: Ateromatosis aórtica y coronaria.